Tomografía computada de tórax

Hallazgos:
Examen técnicamente adecuado, con buena opacificación de la arteria pulmonar y sus ramas. No se observan defectos de llene en las ramas de la arteria pulmonar compatibles con trombos. Tronco de la arteria pulmonar de 28 mm de diámetro. Corazón de tamaño conservado, con relación VD/VI < 1. Grandes vasos mediastínicos de trayecto y calibre normal. Ateromatosis calcificada aórtica. No se observan linfonodos mediastínicos aumentados de tamaño. Superficies pleurales y pericardio sin alteraciones. Tráquea y bronquios principales permeables. Bronquectasias en segmento anterior del los lóbulos superiores y escaso enfisema, de aspecto secuelar. Pulmones sin imágenes de condensación ni nódulos sospechosos. Esqueleto torácico sin lesiones traumáticas ni destructivas.

Impresión:
Examen sin evidencia de tromboembolismo pulmonar. Bronquiectasias en los lóbulos superiores. Ateromatosis aórtica.